TC de tórax

Hallazgos:
Ärbol traqueobronquial permeable. Enfisema paraseptal en ambos lóbulos superiores, de predominio derecho, sin cambios significativos. Numerosos nódulos pulmonares sólidos o en vidrio esmerilado, bilaterales, , de hasta 5 mm, en su mayoría ausentes o de menor tamaño en el TC previo. Varios nódulos cavitados que eran de menor tamaño o de densidad sólida; los mayores son de 11, 7 mm en el segmento posterior del LII (imagen 131), de 11 mm en el segmento apical del LSD (imagen 50) y de 9.9 mm en el segmento basal posterior del lóbulo inferior derecho (imagen 130). Persiste oclusión de la VCS, distal a la punta de catéter de hemodiálisis, con circulación colateral principalmente a la vena ácigos, vena cava superior izquierda persistente. No se visualiza derrame pleural ni neumotórax. Grandes vasos o mediastínicos de calibre y trayecto conservados. No se observan adenopatías mediastínicas. Corazón de tamaño normal. Nódulo tiroideo derecho sin cambios. Reservorio de catéter de hemodiálisis de ubicación subcutánea en la pared toráxica anterior derecha. No se observan lesiones óseas toráxicas destructivas.

Impresión diagnóstica:
Metástasis pulmonares , en su mayoría con aumento de tamaño o cavitados. Trombosis venosa crónica de la vena cava superior, con circulación colateral hacia la vena ácigos y vena cava persistente. Enfisema pulmonar sin cambios